TC de tórax
Descripción de hallazgos: Tráquea y bronquios principales permeables. Pulmones poco insuflados, con tenues opacidades en ambas bases de predominio a derecha, que impresionan como hipoventilatorias, atelectasia pasiva parcial del lóbulo inferior derecho. Aorta y arteria pulmonar de trayecto conservados, existe una dilatación del tronco de la arteria pulmonar que alcanza 39 mm. Calcificación severa de la aorta y las coronarias. Corazón aumentado de tamaño. No observo derrame pleural ni pericárdico. Incidentalmente se observa tiroides aumentado de tamaño, con múltiples nódulos.
Impresión: Opacidades hipo ventilatorias basales de predominio en lóbulo inferior derecho. Ateromatosis aortocoronaria. Cardiomegalia. Signos de hipertensión pulmonar. Bocio nodular.